HALLAZGOS: Árbol tráqueo-bronquial principal permeable. Grandes vasos mediastínicos de trayecto y calibre normal, con algunas placas calcicas parietales en arco áortico. Pulmones bien insuflados, sin imágenes de condensación. Nódulo de 4 mm. en el segmento anterior del LSI. Tenues bandas atelectásicas bibasales. No se observa derrame pleural. No se observa linfonodos mediastínicos aumentados de tamaño. Corazón de tamaño normal.
IMPRESIÓN: Pequeño nódulo pulmonar izquierdo de naturaleza indeterminada.